Hallazgos:
Leve a moderado derrame pleural derecho, sin engrosamiento pleural visible. Condensación subpleural basal posterior derecha. Condensación completa del lóbulo inferior izquierdo con broncograma mucoso en su interior, sin imágenes de necrosis ni cavitación. Condensación en la región posterior del lóbulo superior izquierdo. Leve derrame pleural izquierdo. En el resto del parénquima pulmonar se observan algunos focos de relleno alveolar de distribución peribronquial especialmente en el lóbulo superior derecho. Ateromatosis aórtica y de arterias coronarias. Corazón de tamaño normal. Vía venosa con extremo en vena cava. No se observan linfonodos hiliares o mediastínicos aumentados de tamaño.

Impresión:
Leve derrame pleural bilateral. Condensación del lóbulo inferior izquierdo y focos de relleno alveolar de distribución peribronquial en el lóbulo superior derecho, hallazgos que pueden estar en el contexto de un compromiso infeccioso. Ateromatosis aórtica y de arterias coronarias.